TC de tórax

Descripción de hallazgos:
Aorta torácica de calibre y trayecto conservados en todos sus segmentos. No se observa flap de disección ni hematoma parietal, tampoco cambios inflamatorios perivasculares y placas ateromatosas. La aorta ascendente no presenta placas de ateroma calcificadas. Tronco de la arteria pulmonar de 28 mm de diámetro, sin trombos en sus ramas principales. Arterias subclavias permeables, sin placas ateromatosas. Orígenes de troncos supraaórticos, tronco celíaco, arteria mesentérica superior y arterias renales permeables. Cambios quirúrgicos en relación al arco aórtico distal - istmo aórtico. El diámetro mínimo del vaso este nivel es de 20 x 21 mm. No se observa colaterales sistémicas ni dilatación de arterias mamarias. Corazón de tamaño normal, con aumento de grosor de las paredes del VI, en fin de diástole la pared septal mide 19 mm y la pared lateral 15 mm. Extensas calcificaciones en el plano de la válvula aórtica. El score de calcio es de 3690 UA. Linfonodos mediastínicos de tamaño normal. Linfonodo calcificado axilar izquierdo. Superficies pleurales y pericardio sin alteraciones. Árbol traqueo-bronquial principal permeable. Pulmones sin imágenes de condensación ni nódulos sospechosos. Cisura de la vena ácigos, como variante anatómica. Atelectasia parcial del segmento posterior del lóbulo superior derecho. Esqueleto torácico sin lesiones. La distancia mínima entre la tabla interna del esternón y el pericardio y de 8 mm, medido a nivel del cuerpo distal. Hernia hiatal por deslizamiento.

Impresión:
Esclerosis valvular aórtica severa. Sin signos de recoartación aórtica. Hipertrofia ventricular izquierda. Hernia hiatal.